Hallazgos:
Tráquea y bronquios principales permeables. Pulmones adecuadamente insuflados. No se observan focos de condensación. Nódulos pulmonares bilaterales, algunos de ellos calcificados, el mayor se ubica en la língula y mide 7 mm de diámetro (Imagen 73). Pleura y pericardio normales. Leve crecimiento del ventrículo derecho. Grandes vasos mediastínicos de calibre y trayecto conservado. Placas de ateromas calcificadas, en aorta, coronarias y ramas supraaórticas. Linfonodos mediastínicos e hiliares menores a 10 mm en su eje menor. Esqueleto torácico sin lesiones infiltrativas ni traumáticas evidentes. Nódulo tiroideo izquierdo hipodenso. Linfonodos axilares bilaterales aumentado de tamaño, de hasta 11 mm.

Impresión:
Pequeños nódulos pulmonares bilaterales, de naturaleza indeterminada. Leve crecimiento del ventrículo derecho. Ateromatosis aorto-coronaria y de ramas supraaórticas. Nódulo tiroideo izquierdo. Adenopatías axilares.